Tomografía computada de tórax

Hallazgos:
Árbol traqueobronquial principal permeable. Pequeño bronquio vestigial hacia medial desde el interlobar derecho (bronquio cardíaco) sin engrosamiento parietal ni impactación mucosa. Parénquima pulmonar sin imágenes de condensación. Enfisema pulmonar leve. Opacidades centrolobulillares de esmerilado de predominio lóbulos superiores compatible con bronquiolitis celular. Nódulo sólido en el segmento superior de la língula de 3 mm (Imagen 217). Nódulo sólido en el segmento basal lateral del LII de 4 mm (Imagen 394). Nódulo sólido en el segmento posterior del LSD de 4 mm (Imagen 185). Nódulo sólido en el segmento lateral del LM de 5 mm (Imagen 263). Nódulo sólido en el segmento basal lateral del LID de 4 mm (Imagen 333). Superficies pleurales y pericardio sin alteraciones. Corazón de tamaño normal. Grandes vasos mediastínicos de trayecto y calibre normales. No se observa linfonodos mediastínicos aumentados de tamaño. No se aprecia lesiones óseas traumáticas ni destructivas.

Impresión:
Pequeño nódulos pulmonares de naturaleza indeterminada, menores de 6mm. Se sugiere control en 12 meses. Leve enfisema pulmonar, asociado a signos de bronquiolitis respiratoria.